Tomografía computada de tórax

Hallazgos:
Se contrasta en forma adecuada la arteria pulmonar y sus ramas. Se observa numerosos defectos de llene compatibles con trombos comprometiendo ambas ramas principales , tronco anterior, arterias interlobares, ramas del lóbulo medio, lingular y extensión hacia los segmentos basales de los lóbulos inferiores. A izquierda también se observa defecto de llene en las ramas para el segmento apico posterior. Los defectos obstruyen parcialmente el lumen de las arterias salvo en la arteria del segmento lingular donde la oclusión es completa. Las cámaras cardíacas se observan de tamaño normal. Las relación ventrículo derecho-ventrículo izquierdo es discretamente mayor a 1. No se observa derrame pericárdico. No se observa derrame pleural. En los cortes que incluyen abdomen se observa imágenes sugerentes de cambios post quirúrgicos en el lóbulo hepático derecho.

Impresión:
Tromboembolismo pulmonar bilateral, con signos que sugieren sobrecarga de ventrículo derecho.